TC de tórax
Hallazgos: Árbol traqueo-bronquial principal permeable. Pulmones adecuadamente insuflados, sin imágenes de condensación. Quistes pulmonares aislados. Nódulo pulmonar espiculado de 16 mm en el segmento posterior del lóbulo superior derecho. Nódulo pulmonar ovalado de 15 mm de bordes bien delimitados en el segmento superior del lóbulo inferior derecho. Otros nódulos pulmonares calcificados de hasta 5 mm, posiblemente benignos. Sin derrame pleural ni pericárdico. Mínima cardiomegalia. Grandes vasos mediastínicos de trayecto y calibre normales. Leve ateromatosis aórtica. Signos tomográficos de anemia. No se observan linfonodos mediastínicos aumentados de tamaño. Esqueleto torácico sin lesiones traumáticas ni infiltrativas evidentes. Nódulo tiroideo izquierdo hipodenso de 19 mm.
Impresión: Nódulo pulmonar del segmento posterior del lóbulo superior derecho de aspecto neoplásico, impresiona menos probable etiología inflamatoria-infecciosa. Nódulo pulmonar del lóbulo inferior derecho de naturaleza indeterminada. Mínima cardiomegalia. Signos tomográficos de anemia. Leve ateromatosis aórtica. Nódulo tiroideo izquierdo.